Informe de TC de tórax

Descripción de hallazgos:
Prominentes bronquiectasias quísticas de predominio central que comprometen todos los lóbulos, mas destacadas en lóbulos superiores, lóbulo medio y en el segmento superior del lóbulo inferior derecho, asociado a condensación perihiliar izquierda en el segmento apicoposterior. Esta condensación presenta en su región más superior una línea semi-circular, hipodensa periférica, que es altamente sospechosa de corresponder a un micetoma en una bronquiectasia Hay una pequeña condensación también en el lóbulo medio. Impactación mucosa de la vía aérea y opacidades nodulares con morfología de árbol en brote focales, aisladas. Opacidades en vidrio esmerilado en ambas bases pulmonares, algo más destacado en el lóbulo inferior izquierdo. No observo derrame pleural ni neumotórax. Corazón de tamaño normal. Mínimo derrame pericárdico laminar. Aorta de trayecto y calibre habitual. No se observan adenopatías mediastínicas. Árbol traqueo bronquial principal permeable.

Impresión:
Bronquiectasias y foco de condensación peri hiliar compatible con Aspergilosis Broncopulmonar Alérgica. Imagen altamente sugerente de un micetoma en el lóbulo superior izquierdo. Los focos de vidrio esmerilado son concordantes con hemorragia pulmonar.